TOMOGRAFÍA COMPUTADA DE TÓRAX

HALLAZGOS:
Árbol traqueobronquial principal permeable. Pulmones sin imagen de condensación. Múltiples nódulos pulmonares sólidos bilaterales, algunos de bordes lobulados, de distribución al azar y en mayor número hacia las bases. Los mayor tamaño miden hasta 11 mm de diámetro y muestran un centro levemente hipodenso. Lesión de aspecto masiforme y alargada en el aspecto superior del mediastino anterior, que mide aproximadamente 28 x 11mm x 24 mm sus diámetros transversos principales y céfalocaudal respectivamente, con realce heterogéneo, sin calcificaciones y localizada en situación retroesternal, delante de los vasos supraaórticos, por arriba y medial a la vena innominada. Adenopatías hiliares bilaterales, la de mayor tamaño a derecha de hasta 14 mm. Adenopatías epipericárdicas, con una de hasta 10 mm que contacta el pericardio (imagen 222). Pequeñas adenopatías periesofágicas inferiores. Pequeño quiste aéreo aislado de 10 mm en la língula. Superficies pleurales sin alteraciones. Pericardio sin derrame. Corazón de tamaño normal. Grandes vasos mediastínicos de trayecto y calibre normales. Ateromatosis calcificada del arco aórtico y vasos supraaórticos. Esqueleto torácico sin lesiones infiltrativas evidentes. Cambios postquirúrgicos de tiroidectomía y en región supraclavicular izquierda.

IMPRESIÓN:
Masa mediastínica anterior, de aspecto sospechoso. Pudiera corresponder a un conglomerado de adenopatías o lesión primaria. Múltiples nódulos sólidos bilaterales, con aspecto de metástasis. Adenopatías mediastínicas e hiliares bilaterales, de aspecto secundario. Ateromatosis aórtica y de vasos supraaórticos.